Informe de TC de tórax
Antecedentes clínicos: Neoplasia papilar de tiroides operado. Nódulos pulmonares. Se cuenta con tomografía del 11 de marzo de 2016 para comparar.
Descripción de hallazgos: Tráquea y bronquios permeables, de calibre conservado. No se observan focos de condensación. Persisten los numerosos nódulos pulmonares bilaterales sin cambios de tamaño y morfología al comparar con estudio previo. No han aparecido nuevos nódulos. Superficies pleurales normales, sin derrame. Aorta torácica y arteria pulmonar de calibre normal. Corazón de tamaño normal. No se observan adenopatías mediastínicas o hiliares. Linfonodos cervicales inferiores y axilares normales. Estructura ósea sin lesiones destructivas o infiltrativas.
Impresión diagnóstica: Nódulos pulmonares bilaterales sin cambios.